TC DE TÓRAX

DESCRIPCIÓN DE HALLAZGOS:
Árbol traqueo bronquial principal permeable. No observo nódulos pulmonares. No observo nódulos ni masas pulmonares, tampoco signos de enfermedad pulmonar intersticial. No observo derrame pleural. En el mediastino se ve que la aorta y la arteria pulmonar son de calibre normal, no se demuestra adenopatías. Corazón de tamaño normal. No hay alteraciones pericárdicas. Secuelas de fracturas costales consolidadas de la tercera a la séptima a derecha.

IMPRESIÓN:
No se observa adenopatías mediastínicas. Fracturas costales consolidadas a derecha.